Tomografía computada de tórax
Antecedentes clínicos: Disnea en estudio.
Hallazgos: Vía aérea principal permeable. Engrosamiento difuso de las paredes bronquiales. Atelectasia del segmento basal medial del lóbulo inferior derecho, con ocupación por contenido hipodenso del lumen bronquial. Micronódulos centrolobulillares mal definidos difusos de predominio en los lóbulos superiores. No se identifica nódulos sospechosos ni focos de condensación. No se observa derrame pleural. Superficie pleural lisa. Grandes vasos mediastínicos de calibre normal. Corazón de tamaño normal. Leve cantidad de líquido pericárdico. Calcificaciones en arterias coronarias. No se observa adenopatías mediastínicas. Pequeña hernia hiatal por deslizamiento. Nódulo tiroideo derecho parcialmente calcificado de 18 mm. Esqueleto torácico sin lesiones traumáticas o infiltrativas. Disminución difusa de la densidad hepática, compatible con esteatosis.
Impresión: Signos de bronquiolitis respiratoria, posiblemente en relación con hábito tabáquico. Atelectasia del segmento basal anterior del lóbulo inferior derecho, con signos de obstrucción bronquial. Leve enfisema pulmonar. Ateromatosis coronaria. Pequeña hernia hiatal. Nódulo tiroideo derecho.